TC de tórax

Descripción de hallazgos:
Árbol tráqueo bronquial principal permeable. Engrosamiento nodular de la pared de la tráquea y disminución de calibre en su tercio medio, con un diámetro mínimo de 6 mm. No se observan imágenes de condensación ni nódulos. Atelectasias subsegmentarias basales bilaterales. Superficies pleurales y pericardio sin alteraciones. Grandes vasos mediastínicos de calibre y trayecto normales. Ateromatosis aórtica. No se observan linfonodos mediastínicos aumentados de tamaño. Alteración de la estructura ósea con múltiples lesiones líticas redondeadas que destruyen la cortical en todos los cuerpos vertebrales torácicos, arcos costales, esternón y escápula derecha, con fractura por aplastamiento de T12 la cual muestra un componente de partes blandas que protruye y estenosa el canal raquídeo. Hernia hiatal por deslizamiento.

Impresión:
Múltiples lesiones líticas de aspecto agresivo. Fractura en hueso patológico del cuerpo vertebral de T12, con componente de partes blandas que protruye y determina estenosis significativa del canal raquídeo. Considerar como primera opción el diagnóstico de mieloma múltiple. Estenosis traqueal. Hernia hiatal por deslizamiento.